TC de tórax

Hallazgos:
Tráquea y bronquios principales permeables. Pulmones poco insuflados, fenómenos atelectásicos en ambas bases pulmonares. No se demostró nódulos sospechosos. Superficies pleurales, pericardio sin alteraciones. Cambios propios de cirugía de revascularización miocárdica. No se demostró adenopatías mediastínicas, ni hiliares. Ateroma calcificado de la aorta y las coronarias.

Impresión diagnóstica:
Cardiopatía coronaria operada.